Tomografía computada de tórax
Hallazgos: Examen técnicamente limitado por falta de inspiración adecuada, lo que disminuye la sensibilidad del estudio. Vía aérea principal permeable. Opacidad pseudonodular que impresiona de relleno alveolar, con broncograma aéreo, ubicada en segmento posterior del lóbulo superior derecho. Discreto engrosamiento septal de predominio hacia ambos ápices, no se asocia a engrosamiento del intersticio peribroncovascular, inespecífico. Banda atelectásica en segmento lingular inferior. Persisten nódulos en el segmento lateral del lóbulo medio y en el segmento apical del lóbulo superior derecho como también en el segmento basal lateral del lóbulo inferior izquierdo, los que impresionan de similar tamaño aunque no son técnicamente comparables dado las limitaciones de este estudio. Corazón de tamaño normal. Superficies pleurales y pericárdicas sin alteraciones. Aorta de trayecto elongado con placas de ateromatosis cálcica en arco y aorta torácica descendente. Se observan calcificaciones en relación a la válvula aórtica. Tronco de la arteria pulmonar de 33 mm. No se observan adenopatías mediastínicas mayores a 10 mm. Nódulo tiroídeo de 27 mm. de diámetro visualizado también en estudio previo de agosto 2012. Fracturas por aplastamiento dorsales, algunas se visualizan en examen previo, destacan fracturas por aplastamiento a nivel de D6 y D8, no visualizadas previamente.
Impresión: Examen limitado por falta de adecuada inspiración. En estas condiciones se observa un pequeño foco de condensación en lóbulo superior derecho. Se sugiere controlar. Atelectasia basal izquierda. Ateromatosis aórtica. Dilatación del tronco de la arteria pulmonar, lo que puede traducir hipertensión pulmonar. Nódulos pulmonares bilaterales visualizados en examen previo aparentemente sin cambios aunque técnicamente no comparables. Nódulo tiroídeo sin cambios respecto a examen previo, que se sugiere evaluar con ecografía. Fracturas dorsales, algunas estables y han aparecido en D6 y D8.